Informe de TC de tórax

Hallazgos:
Adecuada opacificación de la arteria pulmonar y sus ramas principales, no identificando defectos de llene categóricos compatibles con tromboembolismo pulmonar. Corazón de tamaño normal, con adecuada relación de las cámaras ventriculares. Tronco de la arteria pulmonar de calibre normal, mide 22 mm. Restante grandes vasos mediastínicos de calibre y trayecto conservados. Arterias bronquiales menores de 2 mm que nacen de del arco aórtico y de la aorta descendente. Superficies pleurales y pericardio sin alteraciones. Vía aérea central principal permeable. Aumento en densidad y similar extensión de las opacidades pulmonares. Por ejemplo en este control en lóbulos superiores predominan las imágenes de condensación donde antes se apreciaba mayor vidrio esmerilado. Hacia los lóbulos inferiores las imágenes de condensación presentan actualmente distribución predominante peribroncovascular y algunas áreas de respeto subpleural. Se asocian escasas imágenes sugerentes de dilatación bronquial hacia el aspecto posterior de ambos lóbulos inferiores. Adenopatías hiliares derechas de hasta 12 mm. Resto del estudio sin cambios.

Impresión:
Examen sin evidencia tromboembolismo pulmonar. Progresión en densidad de las opacidades pulmonares bilaterales.